Tomografía computada de tórax
Hallazgos: Nodulos calcificados en ambos pulmones sin significado patológico. Persiste el pequeño nódulo en el lóbulo medio, sin cambios. No se han agregado otros nódulos pulmonares. Enfisema y signos de enfermedad intersticial, sin variaciones significativas. Grandes vasos de configuración y calibre normal. Placas ateromatosas calcificadas en aorta. No se observan linfonodos hiliares o mediastínicos aumentados de tamaño. Corazón de tamaño normal.
Impresión: Control Ca de colon. Pequeño nódulo pulmonar en el lóbulo medio sin cambios al comparar con controles previos. Enfisema y enfermedad pulmonar intersticial sin variación.